TOMOGRAFÍA COMPUTADA DE TÓRAX

HALLAZGOS:
Árbol traqueo-bronquial principal permeable. No se observan focos de condensación. Han aparecido numerosos nódulos pulmonares en vidrio esmerilado bilaterales de hasta 10 mm. Leve enfisema pulmonar centrolobulillar que se ha mantenido estable. Bandas atelectásicas en los segmentos anteriores de los lóbulos superiores, lóbulo medio y lóbulo inferior izquierdo, sin variaciones. Superficies pleurales y pericardio sin alteraciones. Corazón de tamaño normal. Ateromatosis de arterias coronarias. Stent en arteria DA. Grandes vasos mediastínicos permeables y de calibre conservado. El tronco de la arteria pulmonar mide 21 mm. La ateromatosis de la aorta y vasos supraaórticos descrita no presenta cambios. No se observan linfonodos mediastínicos aumentados de tamaño. Esqueleto torácico sin lesiones de aspecto agresivo. Reservorio de quimioterapia en región pectoral derecha, con extremo distal de catéter en la unión cavoatrial.

IMPRESIÓN DIAGNÓSTICA:
Aparición de múltiples nódulos pulmonares, que impresionan de naturaleza inflamatoria. Enfisema pulmonar, estable. Ateromatosis aortocoronaria.